TC de tórax

Hallazgos:
Aorta torácica de calibre y trayecto conservados en todos sus segmentos, presenta leve ateromatosis, de predominio hipodenso, principalmente en su tercio medio. No se observan imágenes sugerentes de disección. Tronco de la arteria pulmonar de 22 mm de diámetro. Corazón de tamaño normal. Linfonodos mediastínicos de tamaño normal. Superficies pleurales y pericardio sin alteraciones. Signos de impactación mucosa en algunos bronquios segmentarios basales izquierdos. Finas bandas atelectasias subsegmentarias bibasales, sin imágenes de condensación ni nódulos. Cambios fibrocicatriciales biapicales. Esqueleto torácico sin lesiones.

Impresión:
Escasas placas ateromatosas calcificadas en la aorta torácica.